Informe de TC de tórax
Hallazgos: Nódulo de 2 mm en el lobulo superior derecho y nódulo en el plano de la cisura mayor a izquierda sin cambios con respecto a control previo. Los tres nódulos que habían aparecido en el lobulo inferior izquierdo han aumentado de tamaño (median aproximadamente 3 mm y actualmente dos de ellos miden aproximadamente 6 mm y uno 8 mm). En este lóbulo han aparecido al menos tres nódulos, de aproximadamente 2 mm de diámetro. En el lobulo inferior derecho se identifica al menos cuatro nódulos pulmonares de aproximadamente 5 mm de diámetro, los que en control previo eran prácticamente imperceptibles. En el lobulo superior derecho han aparecido al menos tres pequeños nódulos de aproximadamente 3 mm y tres pequeños nodulos subpleurales no mayores de 2 mm de diámetro, En ambos pulmonares se observa algunas areas de atenuación en vidrio esmerilado de aspecto inespecifico El árbol traqueo bronquial principal se observa permeable. No se observa linfonodos mediastínicos aumentados de tamaño. Las estructuras vasculares mediastínicas no presentan alteraciones significativas. Cámaras cardiacas de tamaño dentro de rangos normales. En la primera, quinta y sexta costillas izquierdas han aparecido focos de fractura hueso patológico, con callo óseo en formación. Las restantes lesiones escleróticas y líticas en cuerpos vertebrales y costillas no presentan variaciones. Catéter de quimioterapia con su extremo distal en vena cava superior.